Tomografía computada de tórax
Antecedentes clínicos: Control neumonía bilateral. Evaluación pre THO. Se compara con estudio del 18-07-19.
Hallazgos: Pulmones poco insufllados. Tubo de traqueostomía bien posicionado. Árbol traqueobronquial principal permeable. Algunas secciones en tráquea distal. Persisten los extensos focos de vidrio esmerilado bilaterales de predominio peribroncovascular, agregándose de imágenes de relleno alveolar y focos de condensación bilaterales de predominio peribronquial. Las mayores áreas de condensación se observan en el segmento posterior del lóbulo superior izquierdo, língula y lóbulo inferior izquierdo. Se ha agregado también leve derrame pleural derecho, con atelectasia casi completa del lóbulo inferior, persistiendo el segmento superior expandido. Derrame pleural laminar izquierdo, similar. Grandes vasos mediastínicos, sin cambios. Corazón de tamaño normal. Pericardio sin derrame. Linfonodos mediastínicos menores de 10 mm. Catéteres venosos derechos con extremos distales en vena cava superior y en aurícula derecha. Se ha retirado el catéter venoso izquierdo. Sonda entero con extremo distal infradiafragmático. Resto del estudio sin cambios.
Impresión: Control de neumonía multifocal, con mayor compromiso parenquimatoso respecto estudio previo, en particular se han agregado focos de condensación y relleno alveolar bilaterales que comprometen mayormente el campo pulmonar izquierdo. Se ha agregado leve de derrame pleural derecho, con atelectasia casi completa del lóbulo inferior. Resto del estudio sin cambios significativos.